TC DE TÓRAX

DESCRIPCIÓN DE HALLAZGOS:
Arbol traqueobronquial principal permeable. No se observa nódulos sospechosos ni imágenes de condensación. Superficie pleural y pericardio sin alteraciones. Corazón de tamaño normal. El tronco de la arteria pulmonar mide 30 mm. Restantes vasos mediastínicos de trayecto y calibre normales. No se observa linfonodos mediastínicos aumentados de tamaño. Esqueleto toráxico sin evidencia de lesiones traumáticas ni infiltrativas evidentes.

IMPRESIÓN:
Examen sin evidencia de diseminación intratorácica de primario conocido.